TC de tórax
Descripción de hallazgos: Artefacto por movimiento respiratorio, que disminuye la calidad de imagen. Vía aérea principal permeable, secreciones traqueales. Tubo traqueal en posición baja, a 13 mm de la carina. Leve dilatación bronquial cilíndrica bilateral. Han aparecido atelectasias que comprometen gran parte del lóbulo inferior derecho y los segmentos superior y basal posterior del lóbulo inferior izquierdo. Nódulos calcificados bibasales e imágenes hiperdensas posteriores en el lóbulo inferior izquierdo. Catéteres yugulares bilaterales, con extremos insinuados en vena cava superior. Sonda enteral avanzada a abdomen. Grandes vasos mediastínicos permeables y de calibre normal. Corazón de tamaño normal, no se observa derrame pericárdico. Derrame pleural laminar izquierdo. No se observaron adenopatías. Sin lesiones óseas de carácter agresivo. Bocio difuso.
Impresión: Atelectasia de lóbulos inferiores. Derrame pleural laminar izquierdo. Resto del examen sin cambios significativos.